Tomografía computada de tórax
Descripción de hallazgos: Se obtuvo buena representación del tronco y las ramas de la arteria pulmonar. No se observan defectos de llenado sugerentes de trombos. Calibre del tronco de la arteria pulmonar alcanza 2,2 cm. La relación entre el diámetro del ventrículo derecho y el ventrículo izquierdo es menor a 1. No se observa derrame pericárdico ni derrame pleural. A nivel del parénquima pulmonar no observo focos de condensación. El calibre de las arterias bronquiales se encuentra dentro de lo normal. Nódulo pulmonar basal izquierdo, de aspecto inespecífico, que mide 7 mm. En lóbulo superior derecho segmento anterior se identifica otro nódulo redondeado que mide 2,6 mm de diámetro mayor. Nodulo suprarrenal derecho de 15 mm
Impresión: Examen negativo para TEP. Nódulos pulmonares de aspecto inespecífico. Nodulo suprarrenal derecho que se sugiere caracterizar con RM